TC DE TÓRAX

DESCRIPCIÓN DE HALLAZGOS:
En el territorio vascular pulmonar no se observan defectos de llene que sugieran tromboembolismo. El tronco de la arteria pulmonar es de calibre normal y la relación ventrículo derecho-ventrículo izquierdo es menor de 1. Ateromatosis aórtica y de troncos supraaórticos. Corazón de tamaño normal. No se observan linfonodos hiliares o mediastínicos aumentados de tamaño. En el parénquima pulmonar se visualizan algunas opacidades lineales de aspecto residual en el lóbulo superior derecho. Placas pleurales derechas calcificadas que impresionan sin trascendencia patológica actual. No se observa derrame pleural.

IMPRESIÓN:
Examen negativo para TEP Placas pleurales derechas calcificadas. Ateromatosis aórtica y de arterias coronarias